TOMOGRAFÍA COMPUTADA DE TÓRAX
HALLAZGOS: Contenido hipodenso segmentario en la vena subclavia derecha, asociado a cambios inflamatorios entorno a este vaso. Adecuada permeabilidad de ambas venas yugulares, la confluencias yugulo subclavias y el eje subclavio axilar izquierdo. Aorta y troncos supra aórticos permeables. Nódulo pulmonar de 4 mm en el segmento lateral del lóbulo medio. Finas bandas atelectásicas basales posteriores, en los lóbulos inferiores. No observo adenopatías mediastínicas hiliares ni supraclaviculares. No hay derrame pleural ni derrame pericárdico. No observo costilla cervical.
IMPRESIÓN DIAGNÓSTICA: Trombosis segmentaria de la vena subclavia derecha con fenómenos inflamatorios perivenosos. Nódulo pulmonar de aspecto indeterminado. Finas atelectasias basales.